TC de tórax
Hallazgos: Examen parcialmente limitado por artefactos de movimiento e insuflación insuficiente. Tráquea permeable. Atelectasias pasivas bibasales. Focos de condensación y vidrio esmerilado parcheados bilaterales, de predominio hacia ambas bases, particularmente a derecha. Derrame pleural bilateral, leve a derecha y laminar a izquierda. Leve derrame pericárdico. Corazón aumentado de tamaño en forma global. Electrodos de marcapaso proyectados en el VD, y aurícula derecha. También se observa electrodo epicardico en el VI. Aorta de calibre normal. Aumento calibre de la arteria pulmonar, mide 33 mm. Ateromatosis aortica calcificada. Adenopatía paratraqueal inferior derecha de hasta 11 mm. Existen otros linfonodos mediastínicos no mayores a 10 mm. Arcos costales rudimentarios bilaterales en C7, que se fusionan con arcos costales de C1. Bloques vertebrales entre C7-T 1 y C3-C5 Dispositivo de marcapasos en la pared torácica izquierda.
Impresión diagnóstica: Focos de condensación pulmonares bilaterales de aspecto inflamatorio-infeccioso. Derrame pleural bilateral , mayor a derecha, con atelectasias pasivas asociadas. Cardiomegalia. Signos de hipertensión pulmonar. Leve derrame pericárdico. Ateromatosis aortica calcificada.